Tomografía computada de tórax

Descripción de hallazgos:
Artefacto de movimiento. Árbol traqueo-bronquial principal permeable. Escasas secreciones bronquiales. Foco de condensación en el segmento basal posterior de LID sin imágenes de condensación. Extensas opacidades en vidrio esmerilado de distribución difusa, con compromiso tanto central como periférico de predominio hacia lóbulos superiores, donde además se observa algunos nódulos centrolobulillares. No se aprecian nódulos mayores de 5 mm. No se identifica derrame pleural. Corazón de tamaño normal. Pericardio sin alteraciones Grandes vasos mediastínicos de trayecto y calibre normales. No se observan linfonodos mediastínicos aumentados de tamaño. Esqueleto torácico sin lesiones.

Impresión:
Los hallazgos descritos en el parenquima pulmonar sugieren una etiología inflamatoria-infecciosa. Considerar germen oportunista. Es menos probable focos de hemorragia alveolar